Tomografía computada de tórax

Antecedentes clínicos:
Examen preoperatorio. Cardiopatía coronaria. Tabaquismo.

Descripción de hallazgos:
Tráquea y bronquios permeables. Leve engrosamiento bronquial bilateral. No se observan focos de condensación ni nódulos sospechosos. Algunas opacidades basales posteriores de aspecto residual. No se observa derrame pleural. Aorta torácica y arteria pulmonar de calibre conservado. Placas de calcio la pared aórtica que se distribuyen en el cayado y aorta descendente. También algunas placas de calcio en la raíz aórtica. En la aorta ascendente no se observan placas. Gruesas calcificaciones en arterias coronarias. Corazón de tamaño normal. No se observan adenopatías hiliares o mediastínicas. Linfonodos cervicales inferiores y axilares normales. Cambios degenerativos de columna dorsal.

Impresión:
Aterosclerosis aórtica y coronaria.